Informe de TC de tórax
Descripción de hallazgos: Se observa contraste adecuado de la arteria pulmonar y sus ramas. El tronco de la arteria pulmonar se observa dilatado. No se observa imágenes sugerentes de trombos. Se observa signos de edema del intersticio axial peribroncovascular central. Pequeño foco de condensación en el lóbulo medio posiblemente por atelectasia pasiva secundario a ascenso de la cúpula frénica. No se observa derrame pleural. Cámaras cardíacas aumentadas de tamaño, predominantemente derechas. Se observa algunos septos interlobulillares engrosados, lo que puede corresponder a una manifestación de edema cardiogénico. Ateromatosis cálcica aórtica y coronaria.